TC de tórax

Hallazgos:
Árbol traqueo-bronquial principal permeable. No se identifica imágenes de condensación ni nódulos sospechosos. Escaso enfisema pulmonar centrolobulillar. Superficies pleurales y pericardio sin alteraciones. Corazón de tamaño normal. Grandes vasos mediastínicos de trayecto y calibre normales. No se observa linfonodos mediastínicos aumentados de tamaño. Pequeño linfonodo hiliar izquierdo de 7 mm, inespecífico. Esqueleto torácico sin lesiones.

Impresión:
Examen sin evidencias de diseminación de su patología de base. Leve enfisema pulmonar.